Tomografía computada de tórax

Hallazgos:
Leve engrosamiento bronquial difuso. Se identifican áreas de fibrosis caracterizadas por un patrón reticular de predominio periférico, subpleural y basal, asociado a bronquiectasias y bronquiolectasias por tracción, sin panalización. Estas últimas más evidentes en lóbulo medio. Áreas parcheadas de vidrio esmerilado en relación al sitio de fibrosis antes mencionado. No se identifican focos de condensación ni nódulos sospechosos. Calcificaciones pleurales derechas aisladas. Corazón de tamaño normal. Mínima ateromatosis coronaria. Dilatación del tronco de la arteria pulmonar, mide 34 mm. La aorta ascendente mide 41 mm. Calcificaciones parietales del arco y porción descendente de la aorta. No se identifican linfonodos mediastínicos mayores de 10 mm. Esqueleto torácico sin lesiones óseas de aspecto agresivo. Hernia hiatal. En las porciones visibles del abdomen se identifica un y riñones disminuidos de tamaño con adelgazamiento del grosor parenquimatoso y cicatrices renales bilaterales mayor a izquierda, en donde se identifica porción proximal de catéter tipo pigtail. Nódulo suprarrenal derecho, homogéneo, de bordes bien definidos.

Impresión diagnóstica:
Enfermedad pulmonar difusa fibrosante con patrón de probable neumonía intersticial usual (UIP) Dilatación del tronco de la arteria pulmonar, que podría reflejar hipertensión pulmonar. Ateromatosis aortocoronaria. Hernia hiatal.